TOMOGRAFÍA COMPUTADA DE TÓRAX

HALLAZGOS:
Árbol traqueo-bronquial principal permeable. Enfisema pulmonar paraseptal y centrolobulillar bilateral moderado. Pequeñas bandas pleuroparenquimatosas en los ápices pulmonares, con pequeñas calcificaciones, de aspecto cicatricial. Nódulo de 3 mm en el segmento posterior del lóbulo superior izquierdo (imagen 127). Nódulos pulmonares calcificados derechos, benignos. No se observa imágenes de condensación. Superficies pleurales sin alteraciones. Corazón de tamaño normal. Válvula aórtica calcificada. Pericardio sin alteraciones. Grandes vasos mediastínicos de calibre normal. Ateromatosis con placas calcificadas de la aorta, origen de arterias supra-aórticas y arterias coronarias. Masa de partes blandas laríngea en relación a cuerda vocal derecha, concordante con antecedentes. Adenopatías cervicales bajas bilaterales, a izquierda forman un conglomerado, que mide 26 mm. No se observa adenopatías mediastínicas. Esqueleto torácico sin lesiones infiltrativas. Espondilosis dorsal multisegmentaria. Disminución de altura de cuerpo vertebral C6. Catéter central derecho con extremo distal insinuado en aurícula derecha.

IMPRESIÓN DIAGNÓSTICA:
Pequeño nódulo pulmonar del lóbulo superior izquierdo de naturaleza indeterminada. Adenopatías cervicales inferiores. Enfisema pulmonar moderado. Ateromatosis de arterias aorta, coronarias y origen de vasos supra-aorticos.